Tomografía computada de tórax

Descripción de hallazgos:
Aorta de trayecto y calibre normal. No se observa flap de disección, hematoma, estenosis ni pseudoaneurismas. Tronco de la arteria pulmonar mide 23 mm, este y sus ramas principales permeables. Vasos supraaórticos permeables y de calibre normal. Corazón de tamaño normal. Pericardio fino. No se observa adenopatías mediastínicas. Tampoco se identifica derrame pleural ni neumotórax. Vía aérea principal permeable. Tubo traqueal con extremo distal a 42 mm de la carina. Focos de condensaciones en segmentos apical y posterior del LSD, apicoposterior del LSI, todos los segmentos del LID, y basal posterior y lateral del LII, en segmentos basales posteriores predomina el componente atelectásico. Sonda enteral con extremo distal en fondo gástrico. Ginecomastia nodular derecha. Foco esclerótico en el tercio superior del cuerpo esternal asociado a adelgazamiento en el eje transverso que impresiona constitucional. Fractura cabalgada y desplazada del quinto arco costal lateral izquierdo. Fractura conminuta de la escápula izquierda. Fractura del tercio medio de la clavícula izquierda angulada y desplazada. Disyunción acromioclavicular con fractura del extremo distal de la clavícula izquierda. Fracturas desplazadas y anguladas con vértice a izquierda de las apófisis espinosas de T1 y T2 y cervicales bajas visibles. Fracturas de las plataformas superiores de T6 y T7.

Impresión:
Sin evidencia de lesión vascular. Neumonía multifocal. Fractura del quinto arco costal izquierdo desplazada y cabalgada. Ginecomastia nodular derecha.